Informe de TC de tórax
Descripción de hallazgos: Se obtiene adecuada representación del tronco de la arteria pulmonar y sus ramas principales, lobares, segmentarias y subsegmentarias, sin identificar imágenes de trombo. El tronco de la arteria pulmonar mide 25 mm. Aorta torácica de trayecto y calibre normales, mide 27 mm a nivel de la aorta ascendente y 26 mm en la aorta descendente. Troncos supraaórticos de calibre normal. Corazón de tamaño normal, con adecuada relación entre ventrículo izquierdo y ventrículo derecho. No hay derrame pericárdico. No se observan nódulos, masas ni imágenes de condensación en el parénquima pulmonar. Escasos fenómenos hipoventilatorios en el aspecto posterior de ambos lóbulos inferiores. Árbol traqueo bronquial permeable y de calibre normal. No se observa adenopatías axilares, hiliares ni mediastínicas.
Impresión: Examen negativo para TEP.